Informe de TC de tórax
Hallazgos: Examen con buena opacificación de la arteria pulmonar y sus ramas. No se observa defectos de llene en el árbol arterial pulmonar compatibles con trombos. Tronco de la arteria pulmonar de 27 mm de diámetro. Cámaras cardiacas de tamaño conservado, con relación VD/VI < 1. Calcificaciones del anillo mitral. Ateromatosis aórtica, de vasos supraaórticos y arterias coronarias, parcialmente calcificada. No se observa imágenes parietales hiperdensas ni flap de disección. No se observan linfonodos mediastínicos aumentados de tamaño. Superficies pleurales y pericardio sin alteraciones. Árbol traqueo-bronquial principal permeable. Pulmones hipoinsuflados. Ascenso diafragmático derecho. Atelectasias subsegmentarias bibasales. Patrón en vidrio esmerilado de ambas bases pulmonares dado por hipoinsuflación. No se observa imágenes de condensación ni nódulos sospechosos. Esqueleto torácico sin lesiones traumáticas ni infiltrativas evidentes. Espondilosis dorsal. Aumento de tamaño de la glándula tiroides, con algunos pequeños nódulos bilaterales. Pequeña hernia hiatal por deslizamiento. Hígado de tamaño levemente disminuido, de bordes nodulares y aumento de los espacios intercisurales. No se observa lesiones focales. Lesión quística del polo superior del riñón izquierdo, de aspecto simple.
Impresión: Examen sin evidencias de tromboembolismo pulmonar ni síndrome aórtico agudo. Ateromatosis cálcica aórtica, de vasos supraaórticos y arterias coronarias. Bocio. Pequeña hernia hiatal. Signos tomográficos de daño hepático crónico. Quiste simple del riñón izquierdo. Bosniak I